Tomografía computada de tórax
Hallazgos: Árbol traqueo-bronquial principal permeable. Pulmones adecuadamente insuflados, sin imágenes de condensación ni nódulos. Superficies pleurales y pericardio sin alteraciones. Corazón de tamaño normal. Tronco de la arteria pulmonar mide 30 mm con una relación Ap/Ao menor a 1. Grandes vasos mediastínicos de trayecto y calibre normales. Leve ateromatosis aórtica no calcificada. No se observan linfonodos mediastínicos aumentados de tamaño. Esqueleto torácico sin lesiones.
Impresión: Leve ateromatosis aórtica no calcificada.